TC de tórax

Descripción de hallazgos:
Árbol traqueo-bronquial principal permeables. No se observan focos de condensación. Opacidades reticulares bibasales escasas, probablemente por posición decúbito supino. Nódulos sólidos de 6 y 4 mm en el segmento basal lateral del lóbulo inferior derecho, estables desde estudio de abril de 2014. No se observan nódulos mayores 5 mm de aspecto sospechoso. No se observa engrosamiento ni derrame pleural. Tampoco hay neumotórax. Corazón de tamaño normal. No se observa engrosamiento ni derrame pericárdico. Grandes vasos mediastínicos su trayecto y calibre conservado. Escasa ateromatosis de tronco supraaórticos. El estudio angiográfico no muestra signos sugerentes de disección aórtica en su porción visibles ni imágenes compatibles con pseudoaneurimas. No se identifican adenopatías hiliares ni mediastínicas. Esqueleto torácico sin lesiones óseas traumáticas ni destructivas.

Impresión:
Examen sin evidencia imagenológica de síndrome aórtico agudo. Nódulos sólidos basales derechos, sin cambios de de 2014.